TC de tórax

Hallazgos:
Vía aérea principal permeable. Pulmones adecuadamente insuflados, sin imágenes de condensación ni nódulos sospechosos. Atelectasia subsegmentaria bibasales. No se identifica derrame pleural ni neumotórax. Corazón de tamaño normal. No se identifica derrame pericárdico. Grandes vasos mediastínicos de trayecto normal. Tronco de la arteria pulmonar de 31 mm No se observan linfonodos mediastínicos aumentados de tamaño. No se identifica lesiones destructivas en el esqueleto torácico.

Impresión diagnóstica:
Leve dilatación del tronco de la arteria pulmonar. Resto del examen sin hallazgos patológicos.